TC de tórax
Descripción de hallazgos: Árbol tráqueo-bronquial principal permeable, con algunas secreciones en tráquea y bronquios fuentes. Tubo endotraqueal a 40 mm de la carina. Tubos de drenaje izquierdos con sus extremo distales en el espacio pleural, uno posterior a la altura del arco aórtico y otro en la región basal. Pigtails en el espacio pleural basal izquierdo. Significativa disminución del derrame pleural izquierdo y de atelectasia pasiva del lóbulo inferior asociada respecto a control previo. Se ha instalado un tercer catéter pigtail en región apical del espacio pleural izquierdo, donde se encontraba el lóculo de mayor tamaño, que actualmente presenta importante disminución de tamaño. Ya no se visualiza el otro lóculo descrito adyacente. Leve derrame pleural derecho, sin signos de complicación, asociado atelectasia basal. No se observa derrame pericárdico. Catéteres venosos sin cambios. Aumento de densidad del tejido adiposo subcutáneo de la pared torácica anterosuperior compatible con edema. Resto sin cambios.
Impresión: Significativa disminución del derrame loculado a izquierda. Disminución del derrame pleural a derecha. Resto del examen sin cambios.